TC de tórax
Descripción de hallazgos: Árbol tráqueo-bronquial principal permeable. Grandes vasos mediastínicos de trayecto y calibre normal. Pequeña placa calcificada parietal del arco aórtico. El tronco de la arteria pulmonar mide 24mm de diámetro. Pulmones bien insuflados, sin imágenes de condensación ni nódulos. No se observa derrame pleural. No se observa linfonodos mediastínicos aumentados de tamaño. Ganglio hiliar izquierdo de 9 mm. Corazón de tamaño normal. El estudio en ventana ósea no demuestra lesiones infiltrativas ni traumáticas.
Impresión: Discreta ateromatosis cálcica del arco aórtico. Leve aumento de tamaño de ganglio hiliar izquierdo, inespecífico.